Descripción de hallazgos: Árbol tráqueo-bronquial principal permeable. Engrosamiento focal de la pared traqueal que se extiende hacia el lumen, de 7mm. Grandes vasos mediastínicos de trayecto y calibre normal. Aorta con algunas placas calcificadas. No se observan imágenes de condensación ni nódulos. Derrame pleural bilateral mayor a derecha y derrame cisural derecho, asociado a atelectasia de los segmentos más inferiores. Linfonodos mediastínicos paratraqueales derecho levemente aumentado de tamaño. Corazón de tamaño normal. Hernia hiatal.
Impresión diagnóstica: Derrame pleural bilateral, leve a derecha y marginal a izquierda con atelectasia pasiva de segmentos inferiores. Engrosamiento focal de pared bronquial que se sugiere estudiar dirigidamente si clínicamente se justifica.